Descripción de hallazgos:
Árbol traqueo-bronquial principal permeable. Tubo endotraqueal con extremo distal en bronquio fuente derecho. Ha aparecido leve derrame pleural bilateral, mayor a derecha, con atelectasias pasivas parciales del LSD y lóbulos inferiores, No se observa imágenes de condensación ni nódulos sospechosos en los segmentos ventilados. Atelectasia subsegmentaria del LM. Ascenso del hemidiafragma derecho, con compresión de cámaras cardiacas derechas, secundario a hepatomegalia, sin cambios. Leve cantidad de líquido pericárdico, de similar magnitud. Grandes vasos mediastínicos de trayecto normal. Los troncos supraaórticos son vasos pequeños, especialmente las arterias carótidas comunes, se encuentran permeables Catéter yugular derecho con extremo distal en aurícula derecha. Ateromatosis coronaria y de troncos supraorticos. Adenopatías paracardica derecha, subcarinales e hiliar derecha, sin cmabios. Sonda enteral con extremo distal infradiafragmático. Fracturas costales anteriores izquierdas de aspecto reciente. Foco esclerótico en el cuarto arco costal anterior izquierdo, inespecífico.

Impresión:
Leve derrame pleural bilateral, mayor a derecha, con atelectasias secundarias. Intubación monobronquial derecha. Pequeño calibre de troncos supraaórticos, especialmente de arterias carótidas comunes, hallazgo que puede ser de origen constitucional o secundario. Resto sin cambios.